Descripción de hallazgos:
Árbol traqueo-bronquial principal permeable. Nódulo con atenuación en vidrio esmerilado con componente denso en el lóbulo superior derecho de hasta 26 mm de diámetro (imagen 119), de contornos parcialmente definidos, asociado a pequeña calcificación y una banda parenquimatosa que se extiende a la superficie pleural, sin cambios. Pequeño nódulo calcificado de 5 mm pleuro-parenquimatso en el segmento basal posterior del lóbulo inferior derecho (imagen 2 43), sin cambios. Bandas atelectásicas bibasales y en língula. Engrosamiento pleural basal posterior bilateral mayor izquierda, sin cambios. No se identifica derrame pleural ni pericárdico. Corazón de tamaño normal. Grandes vasos mediastínicos de trayecto y calibre normales. Placas ateroma parcialmente calcificado del arco aórtico, de arterias coronarias y de vasos supraaórticos. Catéter de hemodiálisis yugular izquierdo con extremo distal insinuado en la aurícula derecha. Vena yugular interna derecha con importante estenosis, sin flujo visible. Vena subclavia derecha de calibre conservado. Disminución de calibre del tronco venoso braquiocefálico derecho. El tronco venoso braquiocefálico izquierdo de calibre disminuido, presenta un trombo de mayor calibre respecto a examen previo. La vena subclavia y axilar izquierda permeables, de calibre conservado, sin imágenes sugerentes de trombos. Mayor formación de colaterales mediastinicas. Vena vasa superior permeable. No se observan linfonodos mediastínicos aumentados de tamaño. Espondilosis dorsal, no se observan lesiones óseas destructivas. Foco de esclerosis en T10 sin cambios.

Impresión:
Nódulo subsólido, con atenuación en vidrio esmerilado en el lóbulo superior derecho, conocido, sin variaciones en comparación con estudio previo, podría corresponder a una lesión neoplásica. Ateromatosis aortocoronaria vasos supraaórticos. Trombosis crónica de tronco braquicefálico izquierdo, asociado a colaterales mediastinicas, más acentuado que en examen previo. Resto del estudio sin nuevos hallazgos de relevancia consignar.